Tomografía computada de tórax

Antecedentes clínicos:
Control de neoplasia de colon. Nódulo pulmonar. Se cuenta con tomografía previa para comparar de agosto de 2016.

Descripción de hallazgos:
Tráquea y bronquios permeables, de calibre conservado. No se observan focos de condensación. Se ha resuelto el pequeño nódulo del lóbulo inferior izquierdo. No han aparecido otros nódulos. Tenue vidrio esmerilado bibasal, inespecífico. No se observa derrame pleural. Aorta torácica y arteria pulmonar de calibre conservado. Corazón de tamaño normal. No se observan linfonodos hiliares o mediastínicos aumentados de tamaño.

Impresión:
Resolución del pequeño nódulo subsólido de la base izquierda.